Descripción de hallazgos: Examen técnicamente adecuado, con buena opacificación de la arteria pulmonar y sus ramas. No se observan defectos de llene en el árbol arterial pulmonar compatibles con trombos. Tronco de la arteria pulmonar de 20 mm de diámetro. Cámaras cardiacas de tamaño conservado, con relación VD/VI < 1. Marcapasos con electrodos en aurícula y ventrículo derecho. Calcificaciones parietales a nivel aórtico y de arterias coronarias. Árbol traqueo-bronquial principal permeable. Nódulo parcialmente calcificado de 6 mm, en el segmento anterior del LSD. Superficies pleurales y pericardio sin alteraciones. No se observan linfonodos mediastínicos aumentados de tamaño. Cambios degenerativos de columna dorsal.
Impresión: Examen sin evidencias de tromboembolismo pulmonar. Nódulo pulmonar derecho, parcialmente calcificado de aspecto benigno.